Tomografía computada de tórax

Hallazgos:
Artefacto de movimiento respiratorio e hipoinsuflación. Buena opacificación de arteria pulmonar y sus ramas, no se observan defectos de llene sugerentes de trombos. Tronco de arteria pulmonar de calibre normal, mide 29 mm de diámetro transverso. Cámaras cardíacas de tamaño conservado. Relación VD/VI menor a 1. No se observa derrame pleural ni pericárdico. Aorta de calibre normal, con algunas placas ateromatosas cálcicas marginales en arco aórtico y aorta descendente. Linfonodos subaórticos de hasta 12 mm de diámetro menor, los otros linfonodos mediastínicos son de tamaño normal. Adenopatía hiliar izquierda de 15 mm. Árbol traqueo bronquial principal permeable, con tubo traqueal cuyo extremo distal se encuentra a 27 mm de la carina. Pulmones hipoinsuflados, con atelectasia de segmentos basales posteriores. No se observa foco de condensación ni nódulos de aspecto sospechoso. Esqueleto óseo sin alteraciones relevantes. Calcificaciones puntiformes en los senos renales, mayor a derecha.

Impresión:
Examen sin evidencias de tromboembolismo pulmonar. Adenopatía hiliar izquierda y subaórtica, de naturaleza inespecífica. Atelectasias bibasales. Leve ateromatosis aórtica.